Hallazgos:
Árbol traqueobronquial principal permeable. Similar extensión y leve menor densidad de las opacidades en vidrio esmerilado y pequeños focos de condensación de predominio periférico, más marcados a derecha. Enfisema paraseptal leve y centrilobulillar confluente, sin cambios. Leve engrosamiento septal interlobulillar liso bilateral, de predominio apical, sin cambios. Nódulo sólido de 5 mm en segmento apical del lóbulo superior derecho (imagen 114), sin cambios. Leve a moderado derrame pleural bilateral que a derecha presenta menor cuantía que en el estudio previo. Corazón de tamaño normal. No se observa derrame pericárdico. Calcificaciones en arterias coronarias. Grandes vasos mediastínicos de calibre y trayecto normales. Ateromatosis aórtica y de vasos supraaórticos. Persiste sin cambios el trombo de la vena yugular interna derecha, sin burbujas de gas adyacentes, se insinúa en la vena braquiocefálica derecha.. Se ha retirado el catéter venoso central yugular derecho. Catéter PICC line derecho con el extremo distal en la vena cava superior. Reservorio de quimioterapia en la región pectoral derecha con el extremo distal del catéter en la vena cava superior. Adenopatías retrotraqueal, paratraqueal inferior derecha, subcarinal, paracardiaca derecha e hiliares ipsilaterales de hasta 11 mm, de tamaños similares. No se observan lesiones óseas de aspecto agresivo. Fracturas antiguas costales bilaterales y esternales, sin cambios. Dilatación esofágica, con medio de contraste en su lumen. Se ha retirado la sonda enteral. Leve edema del tejido celular subcutáneo de la pared torácica, sin cambios significativos.

Impresión:
Leve a moderado derrame pleural bilateral, de menor cuantía a derecha. Resto del examen sin cambios significativos.